Informe de TC de tórax
Descripción de hallazgos: Pulmones hipoinsuflados, con artefacto de movimiento que deteriora la calidad imagen. Árbol tráqueo-bronquial principal permeable. No se observan imágenes de condensación ni nódulos sospechosos. Atelectasias subsegmentaria del lóbulo medio. Tenue retículo subpleural posterior bilateral, probablemente por hipoventilación. Superficies pleurales y pericardio sin alteraciones. No se observa derrame pleural. Corazón de tamaño normal. Tronco de la arteria pulmonar aumentado de calibre, mide 33 mm a nivel de la bifurcación. Restantes grandes vasos mediastínicos presentan trayecto y calibre normales. trombos murales en el arco aórtico, distal al origen de los vasos supraaórticos. No se observa linfonodos mediastínicos aumentados de tamaño. Esqueleto torácico sin lesiones de aspecto agresivo. Espondilosis dorsal.
Impresión: Examen sin evidencia de neumonía. Aumentado de calibre de la arteria pulmonar, probablemente por hipertensión pulmonar. Trombos murales en arco aórtico. Espondilosis dorsal.